INFORME DE TC DE TÓRAX
HALLAZGOS: Árbol traqueo-bronquial principal permeable. Respecto a examen previo persiste compromiso pulmonar difuso, hay disminución del componente en vidrio esmerilado en lóbulos superiores, persiste sin variación la alteración importante del parénquima pulmonar caracterizado por focos de condensación y bronquiectasias por traccion en los segmentos basales de ambos LI, asociado a opacidades irregulares, algunas en arbol en brote especialmente en lóbulos superiores. Opacidades reticulares de predominio periférico y bibasales. Persisten nódulos descritos de aspecto sólido de 13 mm, 7 mm , 5 mm y 4 mm en el segmento medial del lóbulo medio sin cambios. Persisten las opacidades pleuropulmonares retractiles en ambos vértices. No se identifica lesiones pulmonares cavitadas. No se identifica derrame pleural ni neumotórax. Vasos mediastinicos de trayecto conservado. Corazón de tamaño conservado. Placas de ateroma calcificadas en aorta torácica. Pericardio sin alteraciones. Linfonodos: paratraqueal inferior izquierdo de 11 mm, subcarinal de 16 mm, y paraaórtico de 10 mm. Esqueleto torácico sin lesiones.
IMPRESIÓN: Enfermedad pulmonar difusa fibrosa de patrón no consistente con UIP. Disminución del componente en vidrio esmerilado de lóbulos superiores y persistencia de elementos de neumonía organizada en segmentos basales respecto a estudio previo. Secuelas retractiles en ambos vertices. Nódulos pulmonares de naturaleza indeterminada, estables. Adenopatías mediastínicas. Ateromatosis aórtica.